TC de tórax

Hallazgos:
Árbol tráqueo-bronquial principal permeable. Leve enfisema de lóbulos superiores. Nódulo sólido en el segmento basal posterior del LID de 9 mm (imagen 222). Opacidad cisural aplanado de aproximadamente 3 mm en el segmento anterior del LSD (imagen151). Los nódulos descritos no han variado y no se ha hecho evidente nuevos nódulos. Pleura sin alteraciones. Corazón de tamaño normal. Pericardio sin alteraciones. Grandes vasos mediastínicos de trayecto y calibre normal. No se observa linfonodos mediastínicos aumentados de tamaño. No se observan lesiones infiltrativas óseas.

Impresión:
Nódulos pulmonares, estables.